TOMOGRAFÍA COMPUTADA DE TÓRAX

HALLAZGOS:
Vía aérea principal permeable. No se observa focos de condensación ni nódulos pulmonares sospechosos. No se observa derrame pleural. Grandes vasos mediastínicos permeables y de calibre conservado. Reservorio subcutáneo pectoral derecho con catéter con extremo distal en vena cava superior. Corazón de tamaño normal. No se observa derrame pericárdico. Linfonodos mediastínicos, hiliares y axilares de tamaño normal. Esqueleto torácico sin lesiones destructivas.

IMPRESIÓN:
Sin hallazgos patológicos.